TOMOGRAFÍA COMPUTADA DE TÓRAX
DESCRIPCIÓN DE HALLAZGOS: Árbol tráqueo-bronquial principal permeable. Pulmones bien insuflados, sin imágenes de condensación. Nódulo de 4 mm en segmento apical de LSD. Nódulo de 4 mm en segmento anterior de LSD. Nódulo de 3 mm en segmento posterior de LSD. Nódulo de 4 mm en segmento superior de LII. Pequeñas bandas cicatriciales en región apical izquierda postquirúrgicas y engrosamiento pleural irregular, secundario a pleurodesis. En región apical derecha se observan algunas bulas de hasta 14 mm. En región apical izquierda se observa una bula de 10 mm. Leve enfisema centrolobulillar en lóbulos superiores. No se observa derrame pleural ni neumotórax. Grandes vasos mediastínicos de trayecto y calibre normal. No se observa linfonodos mediastínicos aumentados de tamaño. Corazón de tamaño normal.
IMPRESIÓN: Enfisema pulmonar con bulas en ambas regiones apicales. Cambios post quirúrgicos en región apical izquierda y engrosamiento pleural izquierdo secundario a pleurodesis. Nódulos pulmonares pequeños, de naturaleza indeterminada.